TC de tórax
Hallazgos: Parénquima pulmonar bien insuflado, sin imagen de condensación. Nódulo en vidrio esmerilado de 5 mm en el lóbulo superior derecho (imagen 111). Opacidad nodular mal delimitada en lóbulo inferior derecho de 8 mm (imagen 199). Bronquiectasias quísticas y cilíndricas en lóbulo inferior izquierdo. Opacidad reticulares, pequeñas áreas de panalización y bronquiectasias por tracción de predominio basal y periférico consistente con alteración pulmonar intersticial. No se demostró adenopatías mediastínicas, aumento inespecífico de ganglios hiliares bilaterales, alcanza 8 mm. Ateromatosis aórtica y coronaria. Silueta cardíaca de tamaño normal.
Impresión: Alteración pulmonar intersticial con elementos de fibrosis, patrón de posible UIP. Bronquiectasia del lóbulo inferior izquierdo. Nódulos pulmonares de naturaleza indeterminada. Leve crecimiento de ganglios hiliares bilaterales, inespecífico. Ateromatosis aórtica y coronaria.